Informe de TC de tórax

Descripción de hallazgos:
Marcada alteración de la morfología de la vía aérea y pulmonar caracterizada por bronquiectasias y bronquielectasias por tracción, panal y retículo subpleural y gradiente apico-basal. En los cortes en espiración se observan áreas de atrapamiento aéreo en al menos cuatro lóbulos, lo que es más evidente en los inferiores. Enfisema pulmonar de predominio centrolobulillar en las regiones superiores. No se observan focos de condensación. Nódulo calcificado de 5 mm en el segmento superior del LID (imagen 59). Superficies pleurales y pericardio sin alteraciones. Corazón de tamaño normal. Severas placas ateromatosas calcificadas coronarias. Grandes vasos mediastínicos de trayecto y calibre normales. Moderada ateromatosis calcificada aortica y de vasos supraaorticos. Adenopatías paraaórticas de hasta 10 mm, hiliares de hasta 13 mm, de diámetro menor. Esqueleto torácico sin lesiones traumáticas ni infiltrativas evidentes.

Impresión:
Enfermedad pulmonar intersticial difusa, con extensa fibrosis (panal). La presencia de atrapamiento aéreo puede sugerir una causa secundaria (alveolitis extrínseca). Enfisema pulmonar. Severa ateromatosis coronaria y moderada ateromatosis aortica, calcificadas.